Hallazgos: Vía aérea central permeable. No se identifican imágenes de condensación ni nódulos pulmonares de aspecto sospechoso. Grandes vasos mediastínicos de calibre y trayecto conservado. Superficies pleurales y pericardio sin alteraciones. Corazón de tamaño normal. No se identifican adenopatías mediastínicas ni hiliares. Adenopatía axilar derecha de 33 mm de diámetro mayor y morfología redondeada, marginada por numerosas otras pequeñas adenopatías axilares y retropectorales de morfología redondeada. Aumento de atenuación del tejido celular subcutáneo adyacente a esta lesión, posiblemente en contexto de procedimiento reciente. No se identifican colecciones. Esqueleto torácico sin lesiones infiltrativas o destructivas evidentes. Incurvación escoliótica de convexidad derecha de la columna dorsal
Impresión diagnóstica: Adenopatías axilares derechas. Resto del estudio sin otros hallazgos patológicos.